Informe de TC de tórax
Hallazgos: Tráquea y bronquios principales permeables. No se observa condensación. Superficies pleurales lisas. No se demostró linfonodos mediastínicos mayores de 10 mm, si bien se advierte aumento comparativo del tamaño de estos en compartimentos paratraqueal inferior y suba-aórtico, miden hasta 8 mm. , no confluentes. Corazón de tamaño normal. Pericardio sin alteraciones. Grandes vasos mediastínicos de calibre conservado, permeables. Esqueleto óseo sin lesiones destructivas.
Impresión: Control de linfoma tratado, destaca aumento de tamaño de linfonodos mediastínicos respecto al estudio anterior.